TC de tórax

Hallazgos:
Se observa compromiso de los segmentos anterior y posterior del lobulo superior derecho y porciones subsegmentarias del lobulo medio por una opacidad en vidrio esmerilado con áreas confluentes de condensación. asociado a engrosamiento de los septos. En la base pulmonar izquierda en ubicación subpleural posterior, se observa una imagen quistica de 8 mm. con calcificaciones adyacentes, de aspecto cicatricial. Adenopatías subcarinales y paratraqueales de hasta 14 mm. Corazón de tamaño normal. Aorta de trayecto y calibre habitual. Árbol traqueobronquial principal permeable. En el lobulo tiroideo izquierdo se observa una imagen nodular hipodensa de 8 mm.

Impresión:
Condensación asociada a opacidad en vidrio esmerilado en los segmentos anterior y posterior del lobulo superior derecho y subsegmentario del lobulo medio. Adenopatías subcarinales y paratraqueales. Pequeño nódulo tiroideo izquierdo.